Antecedentes clínicos de derrame pleural en estudio, ¿tabicado?. No se cuenta con tomografías previas. Hallazgos. Tráquea y bronquios principales de calibre normal, permeables. Pequeños focos de relleno alveolar y nódulos centrolobulillares en el segmento apical del lóbulo superior derecho, algunos con morfología en "árbol en brote". Laminar derrame pleural derecho. Bandas atelectásicas basales derechas. Algunos pequeños nódulos calcificados también el segmento apical del lóbulo superior derecho. Corazón de tamaño y configuración normales. Grandes vasos mediastínicos permeables y de calibre normal. No se identifica adenopatías mediastino. No se observan lesiones óseas. Pequeños nódulos hipodensos tiroideos derechos.
Impresión: Pequeño foco de condensación y signos de bronquiolitis infecciosa en el ápice pulmonar derecho. Entre los diagnósticos diferenciales considerar TBC. Derrame pleural laminar derecho.